Tomografía computada de tórax

Hallazgos:
Disminución de volumen del pulmón izquierdo, el cual se observa de mayor transparencia, con vasos de menor calibre y en menor número. Bronquiectasias cilíndricas en el lóbulo superior e inferior del pulmón izquierdo. No se observa focos de condensación. El árbol traqueo bronquial principal se observa permeable. El tronco de la arteria pulmonar se observa de calibre normal. No se observan linfonodos mediastínicos aumentados de tamaño. Escaso remanente tímico en mediastino anterior. Cámaras cardíacas de tamaño normal.

Impresión:
Las alteraciones descritas son compatibles con una bronquiolitis constrictiva, posiblemente post infecciosa (Síndrome de Swayer James)